TOMOGRAFÍA COMPUTADA DE TÓRAX

HALLAZGOS:
Árbol traqueo-bronquial principal permeable. Nódulos pulmonares bilaterales, menores a 5 mm sin cambios significativos respecto a estudios previos. No han aparecido focos de condensación ni nuevos nódulos. Discreto engrosamiento septal liso en los lóbulos superiores, inespecífico. No se observa derrame pleural ni pericárdico. Corazón de tamaño normal. Grandes vasos mediastínicos de trayecto y calibre conservados. No se identifica adenopatías mediastínicas ni hiliares, algunos linfonodos calcificados paratraqueales. No han aparecido lesiones en el esqueleto torácico. Catéter venoso central izquierdo con extremo distal en vena innominada. Nódulo tiroideo izquierdo sin cambios, mide 8 mm. Pequeña hernia hiatal por deslizamiento.

IMPRESIÓN:
Control de nódulos pulmonares bilaterales, sin cambios respecto a estudios previos. Nódulo tiroideo izquierdo sin cambios. Pequeña hernia hiatal.